Hallazgos: Árbol traqueo-bronquial principal permeable. Pulmones sin imágenes de condensación ni nódulos sospechosos. Superficies pleurales y pericardio sin alteraciones. Corazón de tamaño normal. Grandes vasos mediastínicos de trayecto y calibre normales. No se observa linfonodos mediastínicos aumentados de tamaño. Sin evidencia lesiones óseas traumáticas ni destructivas. Focos de enostosis, sin cambios. Presencia de tejido tímico en mediastino anterior, posiblemente por hiperplasia.
Impresión: Examen sin evidencia de diseminación en el tórax.